Informe de TC de tórax
Hallazgos: Examen técnicamente adecuado, aunque con artefacto de movimiento respiratorio, con buena opacificación de la arteria pulmonar y sus ramas. No se observan defectos de llene en el árbol arterial pulmonar compatibles con trombos. Tronco de la arteria pulmonar de 29 mm de diámetro. Cámaras cardiacas de tamaño conservado, con relación VD/VI < 1. Ateromatosis calcica coronaria. Grandes vasos mediastínicos sin alteraciones. Ateromatosis calcica aortica. No se observan linfonodos mediastínicos aumentados de tamaño. Superficies pleurales y pericardio sin alteraciones. Árbol traqueo-bronquial principal permeable. Campos pulmonares sin imágenes de condensación. Dos nódulos pulmonares sólidos en el segmento medial del lóbulo medio, de hasta 4 mm. No se identifican nódulos mayores a 5 mm. Nódulo calcificado de 3 mm en el segmento anterior del lóbulo superior izquierdo, de aspecto benigno. Enfisea centro lobulillar bilateral de predominio apical. Esqueleto torácico sin lesiones traumáticas ni infiltrativas evidentes.
Impresión diagnóstica: Examen sin evidencias de tromboembolismo pulmonar. Enfisema pulmonar. Nódulos de aspecto indeterminado en el lóbulo medio.